Tomografía computada de tórax
Descripción de hallazgos: No se observan nódulos pulmonares sospechosos. Tráquea y bronquios principales permeables. Estructuras vasculares mediastínicas de trayecto y calibre normales. Corazón de tamaño normal. Pericardio fino. Calcificaciones en arterias coronarias. No se observa linfonodos mediastínicos aumentada tamaño.